Tomografía computada de tórax
Hallazgos: Examen técnicamente adecuado, con buena opacificación de la arteria pulmonar y sus ramas. Defecto de llene en rama subsegmentaria del lóbulo superior derecho, y en ramas para los segmentos basal posterior y lateral del lóbulo inferior de este mismo lado. En el resto del territorio vascular no se observan trombos. El tronco de la arteria pulmonar aumentada de calibre, mide 34 mm. Corazón de tamaño normal, con una relación VD - VI menor de 1. Aparente engrosamiento de la pared ventricular izquierda en el ápex. Stent en la descendente anterior. Cambios postquirúrgicos de revascularización miocárdica. Aorta de calibre y trayecto adecuado. Placas ateromatosas calcificadas en arco y aorta descendentes, arteria subclavia izquierda y tronco arterial braquicefálico. No se observan linfonodos mediastínicos aumentados de tamaño. Superficies pleurales y pericardio sin alteraciones. Árbol traqueo-bronquial principal permeable. No se observan imágenes de condensación ni nódulos mayores a 4mm. Esqueleto torácico sin lesiones traumáticas ni infiltrativas evidentes. Alambres de esternotomía continuos.
Impresión: Hallazgos compatibles con tromboembolismo pulmonar, sin signos sugerentes sobrecarga derecha. Tronco arterial pulmonar dilatado. Aterosclerosis aorto-coronaria y de vasos supra-aorticos.